Hallazgos: Vía aérea principal permeable. Leve engrosamiento de paredes bronquiales. Foco de condensación y atelectasia del lóbulo inferior izquierdo. Algunas opacidades en vidrio esmerilado peribroncovasculares en el lóbulo superior izquierdo. Leve derrame pleural bilateral. Atelectasias basales derechas. No se identifica nódulos sospechosos. Leve engrosamiento septal liso, sugerente de edema. Aumento de calibre del tronco de la arteria pulmonar hasta 33 mm. Calcificaciones parietales aórticas y en troncos supraaórticos. Corazón de tamaño conservado. Calcificaciones del anillo mitral. No se observa derrame pericárdico. Linfonodos mediastínicos de tamaño normal. Esqueleto torácico sin lesiones infiltrativas. Disminución de densidad difusa del parénquima hepático. Calcificación completa de la pared vesicular.
Impresión: Condensación y atelectasia del lóbulo inferior izquierdo y vidrio esmerilado en el lóbulo superior izquierdo, que pueden ser de origen inflamatorio - infeccioso. Leve derrame pleural bilateral. Dilatación de la arteria pulmonar. Ateromatosis aórtica. Esteatosis hepática difusa. Vesícula en porcelana.